Informe de TC de tórax

Hallazgos:
Nódulo tiroídeo derecho, parcialmente definido, de 10 x 19 mm, con calcificaciones en su interior y que no realza tras la administración del medio de contraste. Árbol tráqueo-bronquial principal permeable. Grandes vasos mediastínicos de trayecto y calibre normal. Pulmones bien insuflados, sin sombras de condensación. Nódulo poligonal adosado de 3 mm en el segmento basal lateral del LII. No se observa derrame pleural. Linfonodos mediastinicos calcificados. Corazón de tamaño normal.

Impresión diagnóstica:
Nódulo pulmonar del LII, adosado a la superficie pleural, posiblemente linfonodo intrapulmonar Nódulo tiroídeo derecho.